Hallazgos:
Deformidad de la pared torácica anterior, caracterizada con una disminución del diámetro anteroposterior, de modo que el índice de Haller es de 3,1, inclinación del esternon de 17° con el lado derecho mas alto, e icurvacion de cartílagos costales derechos. Árbol tráqueo-bronquial principal permeable. Grandes vasos mediastínicos de trayecto y calibre normal. Pulmones bien insuflados, sin sombras de condensación, nódulo poligonal de 4 mm. del segmento lateral del LM. No se observa derrame pleural. No se observa linfonodos mediastínicos aumentados de tamaño. Corazón de tamaño normal.

Impresión:
Pectus excavatum y tilt esternal. Nódulo de aspecto benigno del LM.